Informe de TC de tórax

Descripción de hallazgos:
Tráquea y árbol bronquial principal permeable. No se observa focos de consolidación. Múltiples nódulos pulmonares bilaterales de ubicación subpleural, de hasta 4 mm. Nódulo calcificado de 3 mm en el segmento anterior del lóbulo superior derecho, benigno. No se observa neumotórax ni derrame pleural. Grandes vasos mediastínicos de calibre y trayecto conservados, con placa de ateromas calcificadas en la aorta. Corazón aumento de tamaño con aumento de diámetro de las cavidades derechas. No se identifica linfonodos mediastínicos aumentados de tamaño. Numerosos nodulos escleroticos en costillas, vertebras, clavícula derecha y escápula derecha. .

Impresión:
Nódulos pulmonares subpleurales de naturaleza indeterminada. Nodulos escleroticos costales y vertebrales compatibles con implantes secundarios. Ateromatosis cálcica aórtica. Cardiomegalia.